TC de tórax
Hallazgos: Árbol traqueo-bronquial principal permeable. Engrosamiento parietal bronquial bilateral, mayor en los lóbulos inferiores. No se observa dilatación bronquial. Leve enfisema centrolobulillar en el pulmón izquierdo. Condensaciones y atelectasias de contornos mal delimitados en el lóbulo inferior izquierdo y segmento lingular inferior, asociado a algunas opacidades centrolobulillares bibasales. Condensación lingular inferior Condensación y atelectasia en el lóbulo inferior derecho, con broncograma mucoso. Engrosamiento liso de septos interlobulillares. Leve derrame pleural bilateral, mayor a derecha. Superficies pleurales y pericardio sin alteraciones. Corazón aumentado de tamaño, con dilatación de la aurícula izquierda. Calcificaciones en arterias coronarias. Grandes vasos mediastínicos de trayecto y calibre normales. Calcificaciones parietales en el cayado y vasos supraaórticos. Dilatación acentuada de arteria bronquial derecha, con cambios ateromatosos. Linfonodos mediastínicos e hiliares derechas levemente aumentados de tamaño. Fracturas por aplastamiento de cuerpos vertebrales. Barras y tornillos de fijación en columna dorsolumbar.
Impresión: Signos inflamatorios bronquiales. Focos de condensación basales con atelectasia en el LID, que impresionan en el contexto de un compromiso infeccioso. Leve derrame pleural bilateral, mayor a derecha. Cardiomegalia con dilatación de la aurícula izquierda. Leve engrosamiento septal que puede traducir edema intersticial. Dilatación de arteria bronquial derecha. Ateromatosis aorto-coronaria y de vasos supraaórticos.